Hallazgos: Examen técnicamente adecuado, con buena opacificación de la arteria pulmonar. No se observa defectos de llene en el árbol arterial pulmonar compatible con trombos. El tronco de la arteria pulmonar mide 28 mm de diámetro. Corazón aumentado de tamaño, por dilatación ventricular izquierda, con balonamiento apical, relación VD/VI <1. Stent en arteria circunfleja y calcificaciones coronarias. Leve derrame pericárdico. Restantes vasos mediastínicos de trayecto y calibre conservados. Ateromatosis cálcica aórtica. Derrame pleural bilateral, moderado a derecha. Adenopatía cervical de 10mm. No se observa linfonodos mediastínicos o hiliares aumentados de tamaño. Árbol traqueo bronquial principal permeable. Engrosamiento septal liso bilateral periférico y del intersticio axial. Leve enfisema pulmonar centroacinar. No se observa focos de condensación. Esqueleto torácico sin lesiones de aspecto traumático ni infiltrativo. Hígado de contorno nodular y bordes romos. Leve cantidad de líquido libre peritoneal perihepático y periesplénico.
Impresión: Examen sin evidencia de tromboembolismo pulmonar. Cardiomegalia, por dilatación ventricular izquierda. Derrame pleural bilateral moderado. Signos de edema pulmonar. Ateromatosis aortocoronaria. Leve enfisema pulmonar. Leve derrame pericárdico.